Tomografía computada de tórax
Descripción de hallazgos: Nódulo de 3 mm en el lóbulo superior derecho. Nódulo de 2 mm en el lóbulo inferior derecho. No se observan focos de condensación. Superficies pleurales normales. Catéter venoso con extremo en vena cava superior. Arteria pulmonar principal mide 30 mm. Ateromatosis de arterias coronarias. Linfonodos mediastínicos de tamaño normal. Colelitiasis como hallazgo incidental. Nódulo tiroideo derecho de 9 mm.
Impresión: Examen sin hallazgos sugerentes de neumonia. Pequeño nódulos pulmonares de naturaleza indeterminada. Colelitiasis.